Tomografía computada de tórax
Hallazgos: Árbol tráqueo bronquial principal permeable. No se identifica focos de condensación. Pequeño nódulo pulmonar sólido de 4 mm, en el segmento anterior del LSI (imagen 135), sin cambios respecto a estudio previo. No han aparecido otros nódulos. No se identifica derrame pleural ni neumotórax. Corazón de tamaño normal. Pericardio sin alteraciones. Grandes vasos mediastínicos de trayecto y calibre normales. Ateromatosis cálcica marginal de la aorta. No se observa linfonodos mediastínicos aumentados de tamaño. Discretos cambios degenerativos de la columna dorsal, sin evidencias de lesiones óseas traumáticas ni destructivas. Puente óseo entre primer y segundo arcos costales derechos. Pequeño nódulo tiroideo izquierdo de 5 mm, sin cambios.
Impresión: Nódulo pulmonar izquierdo, sin cambios significativos respecto a estudio previo. Ateromatosis aórtica. Pequeño nódulo tiroideo izquierdo, sin cambios.